TC de tórax

Descripción de hallazgos:
Examen técnicamente adecuado, con buena opacificación de la arteria pulmonar y sus ramas. No se observan defectos de llene en el árbol arterial pulmonar compatibles con trombos. Tronco de la arteria pulmonar de 26 mm de diámetro. Cámaras cardiacas de tamaño levemente aumnetado, con relación VD/VI < 1. Calcificación de la válvula mitral. Grandes vasos mediastínicos sin alteraciones. Ateromatosis aórtica, de troncos supraaórticos y de arterias coronarias. No se observan linfonodos mediastínicos aumentados de tamaño. Derrame pleural laminar izquierdo. Pericardio sin alteraciones. Árbol traqueo-bronquial principal permeable. Pulmones hipoinsuflados. Bandas atelectásicas subsegmentarias basales bilaterales, mayor a izquierda. Esqueleto torácico sin lesiones traumáticas ni infiltrativas evidentes.

Impresión:
Examen sin evidencias de tromboembolismo pulmonar. Cardiomegalia leve. Derrame pleural laminar izquierdo. Bandas atelectásicas subsegmentarias basales bilaterales, mayor a izquierda. Ateromatosis aórtica, de troncos supraaórticos y arterias coronarias.